Informe de TC de tórax
Antecedentes: Neoplasia de recto operado el año 2013. Obs metástasis hepática.
Descripción de hallazgos: Tráquea y bronquios permeables Nódulos pulmonares bilaterales de distintos tamaños, de contornos bien delimitados, de hasta 7 mm (imagen 180) compatibles con metástasis. Superficies pleurales normales. Grandes vasos mediastínicos son de calibre conservado. Aterosclerosis aórtica. Corazón de tamaño normal. Linfonodos hiliares y mediastínicos de tamaño normal. Estructura ósea sin lesiones.
Impresión: Nódulos pulmonares bilaterales compatibles con metástasis.